Tomografía computada de tórax

Hallazgos:
Árbol tráqueo-bronquial principal permeable. Grandes vasos mediastínicos de trayecto y calibre normal. Foco de condensación en el segmento anterior del LSI y segmento basal posterior del LID con pequeña cavitación central y áreas en vidrio esmerilado. Bandas atelectásicas basales derechas. Quistes aéreo adyacentes a la arteria interlobar inferior, de 15 mm de diámetro mayor, de paredes finas. Derrame pleural izquierdo laminar. No se observa linfonodos mediastínicos aumentados de tamaño. Corazón de tamaño normal. Ha disminuido la colección periesplénica.

Impresión:
Neumonia multifocal cavitada.